Hallazgos: Tráquea y bronquios principales permeables. Escasa secreciones traqueales. Múltiples nódulos pulmonares de todos los lóbulos, sólidos, de distribución azarosa y de distinto tamaño. Los nódulos de mayor tamaño localizados en el segmento basal posterior del lóbulo inferior derecho (imagen 244), en el segmento posterior del lóbulo superior derecho (imagen 124) y en el segmento basal posterior del lóbulo inferior izquierdo (imagen 234), que en el estudio previo medían 22 mm, 18 mm y 20 mm, actualmente miden 30 mm, 26 mm y 26 mm, respectivamente. Además ha aparecido vidrio esmerilado circundante a los nódulos de mayor tamaño descritos en los lóbulos superior derecho e inferior derecho. Restantes nódulos pulmonares presentan estabilidad tamaño. No han aparecido nuevos nódulos pulmonares. Superficies pleurales sin alteraciones. Corazón de tamaño normal. Pericardio fino. Aorta de calibre normal. Presenta mínima ateromatosis. Tronco de la arteria pulmonar mide 32 mm. No se observa linfonodos aumento de tamaño. Esqueleto torácico sin lesiones destructivas.
Impresión diagnóstica: Aumento de tamaño del los nódulos pulmonares y aparición de halo de vidrio esmerilado en algunos de ellos que puede traducir sangramiento. Resto del estudio sin cambios significativos.